TOMOGRAFÍA COMPUTADA DE TÓRAX

HALLAZGOS:
Traquea y bronquios permeables, de calibre normal. Parénquima pulmonar de estructura conservada, con foco de condensación basal posterior izquierdo y leve aumento de densidad del vidrio esmerilado del resto del lóbulo inferior. Derrame pleural izquierdo laminar. Grandes vasos de trayecto y calibre conservado. En el territorio vascular pulmonar no se observan defectos de llene que sugieran tromboembolismo. Corazón de tamaño normal. Pericardio sin alteraciones. Linfonodos mediastínicos e hiliares izquierdos levemente aumentados de tamaño.

IMPRESIÓN:
Hallazgos compatibles con neumonia del lóbulo inferior izquierdo en vías de resolución.